Informe de TC de tórax
Descripción de hallazgos: Árbol traqueo-bronquial principal permeable. Persisten las bronquiectasias cilíndricas en lóbulos superiores y predominantemente varicosas en lóbulo medio y lingular inferior, algunas con impactación mucosa descritas previamente. Atelectasia cicatricial en lóbulo medio y segmento lingular inferior, con algunos micronódulos calcificados. No se observa focos de condensación ni nódulos pulmonares sospechosos. No se identifica derrame pleural. Corazón aumentado de tamaño, a expensas de cámaras izquierdas. Pericardio sin alteraciones. Vasos mediastínicos de calibre conservado. No se observa adenopatías mediastínicas, hiliares ni axilares. Esqueleto torácico sin lesiones óseas de aspecto agresivo. Leve espondilosis dorsal. Marcapasos pectoral izquierdo con electrodo distal ubicado en ventrículo derecho.
Impresión diagnóstica: No se identifican signos de fibrosis. Bronquiectasias y atelectasia parcial en lóbulos medio y língula, Corazón aumentado de tamaño a expensas de cámaras izquierdas.